Informe de TC de tórax
Hallazgos: Se logra adecuado contraste a nivel de arteria pulmonar y ramas segmentarias. No se observan defectos de llene sugerentes de trombos. Arteria pulmonar a nivel de la bifurcación de calibre normal, mide 25 mm Cámaras cardiacas de tamaño normal, sin desviación de septo y con relación VD/VI menor a 1. Árbol tráqueo-bronquial principal permeable. Grandes vasos mediastínicos de trayecto y calibre normal. La aorta ascendente mide 26 mm y la descendente 20 mm. Pulmones bien insuflados, sin imágenes de condensación ni nódulos mayores a 2 mm. No se observa derrame pleural ni pericardico. No se observa linfonodos mediastínicos aumentados de tamaño. Esqueleto óseo sin alteraciones.
Impresión diagnóstica: Examen negativo para tromboembolismo pulmonar.